TC DE TÓRAX

DESCRIPCIÓN DE HALLAZGOS:
Artefacto de movimiento respiratorio y estudio en espiración, lo que degrada la calidad de imagen. Se logra adecuado contraste a nivel de arteria pulmonar y ramas segmentarias. No se observan defectos de llene sugerentes de trombos. Arteria pulmonar a nivel de la bifurcación de calibre normal, mide 22 mm. Discreto crecimiento de cavidades cardiacas derechas, sin desviación de septo. Aorta de calibre normal. Placas de ateroma calcificadas en aorta y vasos arteriales supraaórticos. Árbol tráqueo-bronquial principal permeable. Leve engrosamiento del intersticio axial bilateral. Pulmones sin imágenes de condensación ni nódulos mayores de 4 mm. Atelectasias subsegmentarias en la base pulmonar derecha. Tenues patrón de atenuación en mosaico pulmonar bilateral. No se observa derrame pleural. No se observa linfonodos mediastínicos aumentados de tamaño. Focos de adelgazamiento del parénquima renal bilaterales.

IMPRESIÓN:
Examen sin evidencia de tromboembolismo pulmonar. Algunos signos de edema intersticial pulmonar. Discreto crecimiento de cámaras cardiacas derechas. Ateromatosis de la aorta y vasos arteriales supraaórticos.